TOMOGRAFÍA COMPUTADA DE TÓRAX

DESCRIPCIÓN DE HALLAZGOS:
Árbol tráqueo-bronquial principal permeable. Grandes vasos mediastínicos de trayecto y calibre normal. No se identifica imágenes de condensación ni nódulos sospechosos. Pequeño nódulo de 3 mm en el segmento anterior de lóbulo superior derecho (imagen 100), inespecífico. No se observa derrame pleural ni pericárdico. No se observa adenopatías mediastínicas. Corazón de tamaño normal. Esqueleto torácico sin lesiones traumáticas ni destructivas.

IMPRESIÓN:
Examen sin hallazgos de significado patológico.